Hallazgos:
Árbol tráqueo bronquial principal permeable. No se observan imágenes de condensación ni nódulos. Superficies pleurales y pericardio sin alteraciones. Corazón de tamaño normal. Grandes vasos mediastínicos de calibre y trayecto conservado. No se observan linfonodos aumentados de tamaño en el mediastino. Se observan algunos linfonodos cervicales bajos de tamaño normal. Tejido con densidad de partes blandas peritraqueal, de aspecto cicatricial. No se observa lesiones óseas destructivas en el esqueleto torácico.

Impresión:
No se observan hallazgos evidentes de una recidiva. Tejido cicatricial peritraqueal.